Informe de TC de tórax

Hallazgos:
Árbol traqueo-bronquial principal permeable. No se observa focos de condensación. Nódulo sólido subpleural triangular de 5 mm en el segmento lateral del lóbulo medio (imagen 157), impresiona linfonodo pulmonar. Nódulo de 2 mm en el segmento lateral del lóbulo medio (imagen 172). No se observa derrame pleural ni neumotórax. Corazón de tamaño normal. No se observa derrame pericárdico. Grandes vasos mediastínicos de trayecto y calibre normales. No se observa linfonodos mediastínicos, axilares ni hiliares aumentados de tamaño. Nódulo tiroideo izquierdo hipodenso de 4 mm. Esqueleto torácico sin evidencia de lesión traumática ni destructiva.

Impresión:
Pequeño nódulo en el lóbulo medio, inespecífico.